Descripción de hallazgos:
Enfermedad pulmonar difusa caracterizada por la presencia de densidades reticulares intralobulillares, en algunas áreas asociadas a bronquiolectasias por tracción lo que indica desarrollo de fibrosis (particularmente en lobulo medio). Escasas imágenes de panalización. En los senos costofrénicos posteriores de ambos lóbulos inferiores este compromiso se asocia a áreas hiperlúcidas sin pared definida que impresionan corresponder a compromiso enfisematoso asociado. En los lóbulos superiores se observa además algunas áreas de aumento de la atenuación en vidrio esmerilado, con una marcada distribución peribroncovascular y periférica. Escasas imágenes de enfisema paraseptal en ambos lóbulos superiores. En el segmento anterior del lóbulo superior izquierdo se identifica un nódulo de 9 mm de diámetro, no calcificado. Las estructuras vasculares mediastínicas no presentan alteraciones salvo una discreta elongacion del tronco arterial braquiocefálico y escasas placas ateromatosas calcificadas en las paredes aórticas. En mediastino se observa discreto aumento de tamaño de algunos linfonodos traqueales, aortopulmonares y subcarinales, algunos de ellos calcificados. Cámaras cardiacas de tamaño normal. Calcificaciones en arterias coronarias. No se observa derrame pleural. No se observa derrame pericárdico.

Impresión:
Enfermedad pulmonar difusa con elementos de fibrosis y enfisema asociado. El patrón de fibrosis no tiene atributos de especificidad (ausencia de panal como elemento principal). La distribución peribroncovascular de las imágenes en los lóbulos superiores pueden guardar relación con una enfermedad por inhalación. Nódulo en el lóbulo superior izquierdo de naturaleza indeterminada. Por su tamaño es susceptible de estudio con PET-CT o punción percutáneo.